Informe de TC de tórax
ANTECEDENTES CLINICOS: Artritis séptica. Derrame pleural. Control. Se cuenta con tomografías previas para comparar. HALLAGOS: Tráquea y bronquios permeables, de calibre conservado. Al comparar con estudio anterior ha disminuido el foco de condensación. Bandas atelectásicas en el lóbulo inferior derecho. Ha disminuído el derrame pleural, sin embargo con el uso de contraste endovenoso se observa importan realce de las hojas pleurales, lo que se asocia a aumento de densidad del tejido adiposo extra-pleural compatible con cambios inflamatorios. No se observan procesos óseos destructivos. No se observa evidente aumento de partes blandas en relación a las barras de estabilización de columna que se observan y que corresponden a una cirugía previa. También ha disminuido los cambios inflamatorios en la articulación esterno-clavicular izquierda y ha regresado la condensación que se observaba en estudios anteriores en la región supra-esternal. No se han agregado focos de condensación. Grandes vasos y corazón sin cambios. No hay adenopatías mediastínicas.
Impresión diagnóstica: Disminución de los cambios inflamatorios de articulación esterno-clavicular. Disminución de foco de condensación basal derecho. Disminución del derrame pleural, este último con importantes cambios inflamatorios pleurales y que se extienden hacia el tejido adiposo extra-pleural.